Tomografía computada de tórax

Hallazgos:
Árbol traqueo bronquial principal permeable. No se observan focos de condensación. Nódulos pulmonares bilaterales sin cambios con respecto a estudio previo. Mínimo enfisema paraseptal apical derecho, sin cambios. Superficies pleurales y pericardio sin alteraciones. Grandes vasos mediastínicos de trayecto y calibre normales. El tronco de la arteria pulmonar mide 20 mm y la aorta ascendente 32 mm y la aorta descendente 25 mm. No se observan actualmente los defectos de llene sugerentes de trombo descritos en el examen previo. Placas de ateroma parcialmente calcificadas en arco aórtico y aorta descendente con algunas ulceraciones pequeñas en esta última. Corazón de tamaño normal. No se observa linfonodos mediastínicos aumentados de tamaño. Linfonodo hiliar izquierdo de 7 mm. No se observan lesiones óseas destructivas del esqueleto torácico. Reservorio en pared torácica anterior izquierda con catéter venoso central subclavio izquierdo con extremo en vena cava superior. Pequeños nódulo hipodensos tiroideos bilaterales de hasta 6 mm a derecha.

Impresión diagnóstica:
Nódulos pulmonares bilaterales de naturaleza indeterminada sin cambios, respecto a examen previo. Ateromatosis aórtica. Mínimo enfisema pulmonar sin cambios. Nódulos tiroideos.